Tomografía computada de tórax

Hallazgos:
Vía aérea principal permeable. No se identifican imágenes de condensación evidentes. Tampoco nódulos de aspecto sospechoso. Atelectasia subsegmentaria del segmento anterior basal del lóbulo inferior derecho asociado a bronquiectasias por tracción, de aspecto secuelar. Atelectasias subsegmentarias bibasales en regiones declive. Mínimo derrame pleural laminar en ambos recesos costofrénicos posteriores, levemente mayor izquierda. Discreto engrosamiento pleural en región declive, asociado a calcificaciones. Cardiomegalia. No se observa derrame pericárdico. Ateromatosis cálcica coronaria. Marcada dilatación del tronco arterial pulmonar de hasta 38 mm. Aorta de calibre normal con placas ateromatosas calcificadas marginales. Vasos supraaórticos de trayecto conservado. No identifico adenopatías mediastínicas, ni hiliares. En el esqueleto torácico se aprecian numerosas lesiones líticas en varios cuerpos vertebrales dorsales y lumbares, en esternón y en algunas costillas, compatibles con su diagnóstico de base. Además se han aparecido fracturas por aplastamiento de D8, D9, L2 y L4. Artrodesis de columna lumbar parcialmente visible con tornillos transpediculares en L2. Imágenes hiperdensas con densidad mayor a 1000 UH en cuerpos vertebrales dorsales altos, sugerentes de focos de enostosis, sin cambios significativos. En los segmentos abdominales visibles se identifica una masa de partes blandas retro duodenal y un quiste simple renal izquierdo, presentes en estudio previo.

Impresión:
Derrame pleural laminar bilateral, mayor izquierda. Engrosamiento pleural bilateral con algunas calcificaciones, sin cambios significativos respecto estudio previo. Atelectasias subsegmentarias bibasales. Cardiomegalia. Dilatación del tronco arterial pulmonar principal. Ateromatosis cálcica aortocoronaria. Numerosas lesiones líticas del esqueleto torácico, compatibles con lesiones secundarias a patología de base. Fracturas por aplastamiento de múltiples cuerpos vertebrales.